Tomografía computada de tórax
Descripción de hallazgos: Árbol traqueo bronquial principal permeable. Nódulo en vidrio esmerilado en segmento apical del lóbulo superior derecho de 5 mm (imagen 71), sin cambios. Nódulo calcificado en segmento ápico - posterior del LSI y nódulo parcialmente calcificado de 5 mm en segmento basal lateral del LID, de aspecto benigno. Nódulos pulmonares de 4 mm en los segmento lingular superior (imagen 151), basal lateral lateral del LII (imagen 222) y basal posterior del lóbulo inferior derecho (imagen 202) sin cambios. Superficies pleurales y pericardio sin alteraciones. Corazón de tamaño normal. No se observa linfonodos mediastínicos aumentado de tamaño. Esqueleto torácico sin lesiones traumáticas ni destructivas. Reservorio de quimioterapia en región pectoral izquierda con extremo distal en vena braquiocefálica izquierda.
Impresión diagnóstica: Pequeños nódulos pulmonares sin cambios significativos respecto a estudio previo.